TC DE TÓRAX
HALLAZGOS: Neumotórax tabicado izquierdo, de menor tamaño respecto a estudio previo, con reexpansión parcial de gran parte del pulmón ipsi lateral. Árbol traqueo bronquial principal permeable. Extensas opacidades en vidrio esmerilado, que ocupa gran parte del lóbulo inferior derecho y lóbulo medio de distribución predominantemente central, que no eran evidentes en estudio previo. La opacidad nodular basal-posterior derecha, descrita en estudios anteriores, se observa de similar tamaño, actualmente mide 12 mm. Persiste nódulo paracisural derecho y nódulos basales ipsi laterales, de similar tamaño. Engrosamiento pleural y material de pleurodesis en ambas bases, sin cambios. No se observa derrame pleural. Pericardio sin alteraciones. Corazón de tamaño normal. Grandes vasos mediastínicos de calibre y trayecto normales. Catéter venoso central izquierdo, con extremo distal en vena ácigos. Reservorio de quimioterapia en región pectoral derecha, con extremo distal en aurícula derecha, sin cambios. Adenopatías paratraqueales superiores e inferiores de hasta 13 mm. Masa de adenopatías axilares y retropectorales derechas de mayor tamaño, respecto a estudio previo que tienden a forma un conglomerado de hasta 57 mm. Esqueleto torácico sin lesiones de aspecto infiltrativo evidente.
IMPRESIÓN: Opacidades pulmonares en vidrio esmerilado nuevas en la base derecha. Considerar neumonía y hemorragia alveolar como principales diagnósticos diferenciales. Masas de adenopatías axilares y retropectoral derechas. Disminución del neumotórax tabicado izquierdo. Catéter venoso izquierdo con extremo distal en la vena ácigos.